Informe de TC de tórax
Descripción de hallazgos: Se logra adecuada opacificación del árbol arterial pulmonar. Grandes vasos mediastínicos de trayecto y calibre normales. No se evidencian defectos de llenado sugerentes de trombos en árbol arterial pulmonar. Calcificaciones áorticas parietales. Tubo endotraqueal bien situado. Sonda enteral pasada a abdomen. Árbol tráqueo-bronquial principal permeable. Neumotórax derecho, con presencia de tabicaciones y nivel lìquido hacia mediastino. Condensación bibasal con broncograma aéreo, más condensación subpleural en segmento inferior de língula. Imágenes difusas en vidrio esmerilado y distribución parchada en pulmón derecho. Engrosamiento septal y del intersticio peribroncovascular correspondiente a congestión cardiogènica. Nódulos densos de hasta 8 mm en segmento basal lateral derecho, sin realce con medio de contraste. No se observa derrame pleural. Linfonodos mediastínicos múltiples de predominio subcarinales. Corazón de tamaño normal.
Impresión: Examen negativo para TEP. Opacidades multiples y asimétricas compatible con cuadro infeccioso.en curso. Congestión cardiogènica. Nódulo sòlido pulmonar basal lateral derecho de naturaleza indeterminada. Neumotórax tabicado con nivel liquido en su interior. Enfisema pulmonar.